DESCRIPCIÓN DE HALLAZGOS: Examen técnicamente adecuado, con buena opacificación de la arteria pulmonar y sus ramas. No se observan defectos de llene en el árbol arterial pulmonar compatibles con trombos. Tronco de la arteria pulmonar de 27 mm de diámetro. Cardiomegalia, con relación VD/VI menor a 1. Resto de los grandes vasos mediastínicos de calibre conservado. Ateromatosis aórtica, de vasos supraaórticos y coronarias. No se observan linfonodos mediastínicos mayores de 10 mm. No se observa derrame pleural ni pericárdico. Leve ascenso de la cúpula frénica derecha. Árbol traqueo-bronquial principal permeable. Leve engrosamiento bronquial asociado a algunos tapones mucosos. Opacidades pulmonares apicales bilaterales, de mayor tamaño a izquierda, asociado a algunas bronquiectasias, de aspecto cicatricial. Opacidad reticulares subpleurales bilaterales, en zona de declive, que puede estar en contexto de hipoinsuflación. Bandas atelectásicas bibasales. Esqueleto torácico sin lesiones óseas destructivas. Cambios degenerativos en la columna dorsolumbar. Lesión de aspecto quística renal izquierda de 18 mm.
IMPRESIÓN: Examen sin evidencia de tromboembolismo pulmonar. Cardiomegalia. Opacidades pulmonares apicales bilaterales, de aspecto cicatriciales Ateromatosis aórtica, de vasos supraaórticos y coronarias. Lesión de aspecto quística renal izquierda.